TC de tórax

Descripción de hallazgos:
En el territorio vascular pulmonar no se observan defectos de llene que sugieran un tromboembolismo. El tronco de la arteria pulmonar mide 3,1 cm. Corazón aumentado de tamaño. La relación ventrículo derecho- ventrículo izquierdo es menor de 1. No se observan linfonodos mediastínicos aumentados de tamaño. Ateromatosis aórtica. Engrosamiento de paredes bronquiales en las regiones centrales de ambos pulmones, especialmente en lóbulos inferiores, lo que puede estar dado por edema intersticial o un compromiso inflamatorio. Leve derrame pleural bilateral mayor a izquierda. Leve condensación subpleural en la língula y asociado al derrame en el lóbulo inferior izquierdo. Bandas atelectásicas en este mismo lóbulo. No se observan signos de loculación del derrame.

Impresión:
Examen negativo para tromboembolismo pulmonar. Leve derrame pleural bilateral mayor a izquierda asociado a condensación subpleural en lóbulo inferior y língula. Ateromatosis aórtica. Corazón aumentado de tamaño.